HALLAZGOS:
Tráquea y bronquios principales permeables. Pulmones adecuadamente insuflados. No se observan focos de condensación. Pequeña atelectasia subsegmentaria en ambos lóbulos inferiores y lóbulo medio. Nódulo sólido de 4 mm en segmento anterior del lóbulo superior derecho (imagen 59). En la misma imagen 59 se observa otro nódulo de 4 mm en la língula. Imagen nodular de 4 mm subcisural derecha (imagen 68), sugerente de linfonodo pulmonar. Pleura y pericardio sin alteraciones. Corazón levemente aumentado de tamaño. Grandes vasos mediastínicos de trayecto y calibre conservado. Linfonodos mediastínicos e hiliares de aspecto normal. Esqueleto torácico sin lesiones infiltrativas ni traumáticas evidentes. Asa de colon que emerge al plano subcutáneo a nivel subcifoideo y se dirige longitudinalmente por la cara anterior línea media del tórax, hasta zona cervical. No se visualiza esófago.

IMPRESIÓN:
Asa colónica ascendida sin signos de complicación. Atelectasias subsegmentarias bilaterales. Nódulos pulmonares menores a 5 mm, de aspecto benigno. Cardiomegalia leve.